TC de tórax

Hallazgos:
Traqueo-bronquial principal permeable. No se observan imágenes de condensación. Opacidades pleuroparenquimatosas apicales bilaterales, de aspecto cicatricial. Nódulo sólido en el segmento basal lateral del lóbulo inferior izquierdo (imagen 210) de mide 5,9 x 5,2 mm, con un volumen de 0,102 ml estimado por evaluación semiautomática, sin cambios significativos. Opacidad nodular aplanada paracisural de 6,6 mm y de morfología poligonal de 6mm en el segmento anterior del lóbulo superior derecho (imagen 120), con el aspecto un linfonodo intrapulmonar, sin cambios. Pericardio y superficie pleural sin alteraciones. Grandes vasos mediastínicos de calibre y trayecto conservado. Corazón de tamaño normal. Esqueleto torácico sin lesiones de aspecto destructivo ni infiltrativo evidentes. Prótesis mamarias retroglandulares bilaterales.

Impresión diagnóstica:
Nódulo sólido en lóbulo inferior izquierdo estable en tamaño, de naturaleza indeterminada.